TC de tórax
Antecedentes: Observación derrame pleural derecho con atelectasia adyacente. Se cuenta con radiografía realizada hace 1 hora.
Descripción de hallazgos: Tráquea y bronquios principales permeables. Foco de condensación de aspecto atelectásico del lóbulo inferior derecho, atelectasia parcial del lóbulo medio y bandas subsegmentarias del lóbulo superior derecho. También se observan atelectasias en banda en base pulmonar izquierda. Moderado derrame pleural derecho de densidad líquida, con leve contenido denso en su aspecto declive. En este estudio no contrastado no se logra definir engrosamientos nodulares pleurales evidentes ni signos de loculación. Líquido pleural laminar izquierdo. Pequeños focos de opacidad en vidrio esmerilado peribroncovasculares de morfología algo nodular que se localizan en ambos lóbulos superiores, en segmento medial del lóbulo medio y en lóbulo inferior derecho. Tenue retículo subpleural bilateral y leve engrosamiento liso septal, esto último posiblemente congestivo. Corazón de tamaño conservado. Calcificaciones en vasos coronarios. Grandes vasos mediastínicos de calibre conservado, con calcificaciones en aorta y vasos supraaórticos, mayor en arterias subclavias. Pericardio fino, sin derrame. Linfonodos mediastínicos menores de 10 mm. Fracturas costales entre los 7º y 11º arcos costales posteriores izquierdos de aspecto reciente, la 9ª, 10ª y 11ª cabalgadas y las 8ª y 9ª fracturadas en 2 partes. Cálculo de 7 mm en riñón izquierdo.
Impresión diagnóstica: Moderado derrame pleural derecho, con contenido denso en porción declive que pudiera ser de origen hemático. Foco de condensación - atelectasia del lóbulo inferior derecho y atelectasias subsegmentarias bilaterales. Pequeñas opacidades en vidrio esmerilado bilateral, posiblemente pequeños focos contusos. Dado antecedente de trauma es menos probable un origen inflamatorio infeccioso. Algunos signos de congestión pulmonar. Ateromatosis aortocoronaria y de vasos supraaórticos. Fracturas costales izquierdas múltiples de aspecto reciente. Nefrolitiasis izquierda.